TC de tórax

Hallazgos:
Catéter con reservorio subcutáneo en hemitórax superior derecho con extremo ubicado en vena cava superior. Clips quirúrgicos en mediastino. No se observa masas en el lecho quirúrgico ni adenopatías mediastínicas. Árbol traqueobronquial principal permeable. Parénquima pulmonar sin imágenes de condensación ni nódulos sospechosos. No se observa derrame pleural. Hernias de Bochdalek bilaterales, sin signos de complicación. Corazón de tamaño normal. Pericardio sin alteraciones. Grandes vasos mediastínicos de trayecto y calibre normales. No se aprecia lesiones óseas traumáticas ni destructivas. Escaso tejido tímico en mediastino anterior, posiblemente por hiperplasia.

Impresión diagnóstica:
Cambios postquirúrgicos mediastínicos. Sin signos de diseminación torácica.